TC de tórax

Hallazgos:
Árbol tráqueo-bronquial principal permeable. No se observa imágenes de condensación. Nódulo pulmonar de 6 mm en el segmento basal posterior izquierdo (imagen 196, serie 1). Alteración de la arquitectura pulmonar caracterizada por disminución de volumen, opacidad reticulares, bronquiectasias y bronquioloectasias por tracción multisegmentarias de predominio derecho, compromiso tanto peribroncovascular como periférico, sin gradiente apical basal. No se observa panal. Superficies pleurales y pericardio sin alteraciones. No se observa derrame. Corazón de tamaño normal. Leve dilatación difusa de la aorta torácica, mide 44 mm de diámetro segmento ascendente, la descendente mide 38 mm. Ateromatosis calcificada de aorta, tronco supraaórtico y arterias coronarias. Dilatación del tronco de la arteria pulmonar, de sus ramas lobares y segmentarias. El tronco de la arteria pulmonar mide 40 mm. Linfonodos paratraqueales pevasculares, subcarinales y subaórticos, de 9 mm. Linfonodos calcificados subcarinales. Cambios degenerativos en columna dorsal. No se observa lesiones óseas destructivas. Nódulo suprarrenal izquierdo, de 12 mm, con densidad de 6 UH.

Impresión diagnóstica:
Enfermedad pulmonar difusa, con elementos de fibrosis, de patrón inconsistente con UIP Cardiomegalia. Signos de hipertensión pulmonar. Ateromatosis calcificada de aorta, tronco supraaórticos y arterias coronarias. Dilatación de aorta ascendente y descendente. Nódulo suprarrenal izquierdo, con las características de adenoma. Nódulo pulmonar basal izquierdo, de naturaleza indeterminada.